INFORME DE TC DE TÓRAX
DESCRIPCIÓN DE HALLAZGOS: Árbol traqueo-bronquial principal permeable. Pulmones adecuadamente insuflados, sin imágenes de condensación ni nódulos sospechosos. Superficies pleurales y pericardio sin alteraciones. Corazón de tamaño normal. Relación VD/VI mayor a 1 Aumento de calibre del tronco de la arteria pulmonar hasta 37 mm. Se observan defectos de llene centrales en el arbol arterial pulmonar compatibles con trombos en ramas para el lóbulo medio, segmentos superior y basales del lóbulo inferior derecho y segmentos basales del lóbulo inferior izquierdo. Aorta de calibre y trayecto normales. No se observan linfonodos mediastínicos aumentados de tamaño. Esqueleto torácico sin lesiones traumáticas ni infiltrativas evidentes.
IMPRESIÓN DIAGNÓSTICA: Tromboembolismo pulmonar bilateral con signos de sobrecarga del VD y aumento de calibre del tronco de la arteria pulmonar. Examen negativo para diseminación de primario conocido.